TC de tórax
Descripción de hallazgos: Vía aérea principal permeable. Traqueostomía bien situada, a 55 mm de la carina. Atelectasia parcial del lóbulo inferior derecho. Foco de condensación en la língula, no evidente en estudio anterior. Derrame pleural leve a izquierda, de menor cuantía que en examen previo. Grandes vasos del mediastino permeables y sin cambios. Corazón de tamaño normal. Linfonodos mediastínicos levemente aumentados de tamaño, también sin variaciones. Catéteres centrales derechos con extremo distal en vena cava superior. Sonda enteral avanzada a abdomen.
Impresión: Aparición de foco de condensación lingular. Derrame pleural izquierdo leve, de menor cuantía. Resto sin cambios significativos.